TC de tórax
Hallazgos: Tráquea y bronquios fuentes permeables. Grandes vasos mediastínicos de calibre y trayecto conservado. Cambios cicatriciales con disminución de volumen en ambos lóbulos superiores. Enfisema centrolobulillar y paraseptal con bulas bilaterales grandes. En el lóbulo superior izquierdo se observa un pequeño focos de aumento de atenuación en vidrio esmerilado periférico adyacente a unas bulas. En el límite entre el lóbulo superior y el medio se observa una lesión aérea de 5.4 x 6.9 x 4.4 cm, de pared gruesa y con un nivel hidroaéreo. Presenta condensación del parénquima. Nódulos pulmonares en ambos lóbulos superiores, el mayor de ellos de 7 mm en el LSI.. No se observa derrame pleural ni neumotórax. No se observa linfonodos mediastínicos aumentados de tamaño. Corazón de tamaño normal. En ventana ósea no se observan otras lesiones.
Impresión: Enfisema centrolobulillar y paraseptal. Focos de condensación en ambos pulmones sospechosos de infección, una de ellas en relación a imagen aérea con un nivel que puede corresponder a una bula infectada. Elementos cicatriciales en ambos lóbulos superiores. Pequeños nódulos pulmonares en ambos lóbulos superiores, de aspecto indeterminado.